Hallazgos: Árbol traqueo-bronquial principal permeable, con disminución de calibre hasta un 50% de la tráquea proximal secundario a neoplasia tiroidea izquierda la cual invade la pared traqueal. Leve engrosamiento parietal bronquial difuso. Algunas secreciones en el bronquio principal derecho. Pulmones adecuadamente insuflados, sin imágenes de condensación. Nódulo pulmonar sólido en el segmento basal superior del LII, en situación paraesofágica (imagen 140) de menor tamaño que en estudio previo, mide 24 mm, previamente 33 mm. Nódulos pulmonares sólidos de distribución aleatoria de 3-4 mm, en el segmento superior del LID (imagen 149), en el segmento medial del LM (imagen 172), dos en el segmento basal del segmento basal posterior del LID (imagen 201 y 209), en el segmento lingular superior (imagen 170) y dos en el segmento basal posterior del LII (imagen 173 y 175), sin cambios significativos respecto a estudio previo. Nódulos pulmonares calcificados de 3-5 mm en el segmento anterior del LSD (imagen 119) y en el segmento superior del LID (imagen 161). Superficies pleurales sin alteraciones. Escaso derrame pericárdico. Corazón de tamaño normal. Calcificaciones coronarias. Grandes vasos mediastínicos de trayecto normal. Ateromatosis mixta aórtica. Disminución de calibre de la vena yugular interna derecha y el tronco venoso braquiocefálico derecho que sugiere secuelas de trombosis. Linfonodos mediastínicos de tamaño normal. En ubicación paratraqueal izquierda y retrotraqueal se identifican linfonodos de hasta 7 mm de diámetro menor. Esqueleto torácico sin lesiones infiltrativas evidentes. Cambios degenerativos de la columna dorsal.
Impresión diagnóstica: Neoplasia tiroidea izquierda con extensión a la pared traqueal, determinando disminución de calibre de la tráquea proximal. Nódulo pulmonar sólido izquierdo de menor tamaño que en estudio previo. Múltiples pequeños nódulos pulmonares, sin cambios. Ateromatosis aortocoronaria.